TC de tórax
Hallazgos: Árbol tráqueo-bronquial principal permeable. Grandes vasos mediastínicos de trayecto y calibre normal. Pulmones bien insuflados, sin imágenes de condensación. No se observan nódulos de aspecto sospechoso. No se observa derrame pleural. No se observa linfonodos mediastínicos aumentados de tamaño. Persiste aumento de tamaño de timo, sin cambios respecto a TC previa. Corazón de tamaño normal.
Impresión: Examen sin evidencia de diseminación tumoral. Sin cambios respecto a TC previa.